TC de tórax

Hallazgos:
Se obtiene una adecuada opacificación de la arteria pulmonar y sus ramas, no se observándose imágenes endoluminales sugerentes de trombos. Tronco de arteria pulmonar de calibre normal Aorta ascendente mide hasta 4 cm de diámetro. Corazón aumentado de tamaño, con relación VD/VI menor a 1. No se observa linfonodos mediastínicos aumentados de tamaño. Árbol tráqueo-bronquial principal permeable. Pulmones bien insuflados, sin imágenes de condensación. No se observa derrame pleural. Pequeá burbuja aerea en articulación esternoclavicular derecha, de aspecto degenerativo.

Impresión diagnóstica:
Examen sin evidencias de TEP. Cardiomegalia leve.